Informe de TC de tórax

Hallazgos:
Artefacto de movimiento respiratorio que limita evaluación de examen. Vía aérea principal permeable. Secreciones mucosas en tráquea, bronquios principales y aparentemente en bronquios segmentarios izquierdos. Cánula de traqueostomía a 24 mm de la carina. Han disminuido las opacidades centrolobulillares en vidrio esmerilado en los segmentos basales y en el lóbulo superior derecho. También han disminuido de tamaño los focos de condensación de los lóbulos inferiores, a derecha actualmente el compromiso es principalmente vidrio esmerilado basal posterior y lateral. Los cambios fibrocicatriciales bilaterales asociados a bronquiectasias - bronquiolectasias por tracción no muestran cambios significativos. Persiste pequeño neumotórax anterior bilateral y ha disminuido neumomediastino. Leve derrame pleural bilateral, menor que en examen previo. Corazón de tamaño normal. Leve derrame pericárdico. Calcificaciones coronarias. Tronco de la arteria pulmonar de 28 mm de diámetro. No se observa linfonodos mediastínicos aumentados de tamaño. Esqueleto torácico sin lesiones de aspecto agresivo. Acentuada incurvación escoliótica de columna dorsal inferior de convexidad izquierda. Catéter venoso central de inserción periférica izquierdo con extremo distal en aurícula derecha. Sonda enteral con extremo distal infradiafragmático. Atrofia muscular difusa, concordante con diagnóstico de referencia. Filtro de vena cava inferior.

Impresión:
Disminución de las opacidades centrolobulillares bilaterales y leve disminución de tamaño de los focos de condensación de lóbulos inferiores, con persistencia de vidrio esmerilado del lóbulo inferior derecho. Disminución del neumomediastino y estabilidad en neumotórax anterior bilateral. Leve derrame pleural bilateral y leve derrame pericárdico. Resto del estudio sin cambios significativos.